TOMOGRAFÍA COMPUTADA DE TÓRAX

HALLAZGOS:
Vía aérea principal permeable. Divertículo traqueal de 5 mm sin cambios. No se observa focos de condensación ni nódulos sospechosos. Persisten las opacidades reticulares bibasales de distribución periférica, asociadas a algunas bandas parenquimatosas de aspecto atelectásico, sin signos de panal. Escaso enfisema centrolobulillar en lóbulos superiores. Quiste de 11 mm en la língula, sin cambios. No se observa derrame pleural. Grandes vasos mediastínicos de calibre conservado, con placas ateromatosas calcificadas aórticas y en troncos supraaórticos. Corazón de tamaño normal. Ateromatosis de arterias coronarias. Pericardio sin alteraciones. No se observan linfonodos mediastínicos mayores a 10 mm. Esqueleto torácico sin lesiones destructivas. Catéter supraclavio derecho, con extremo distal en vena aurícula derecha. Estenosis de la vena cava inferior distal y yugulares internas. Imágenes de aspecto quístico renales bilaterales y hepáticas.

IMPRESIÓN:
Escasos cambios fibróticos pulmonares bibasales, sin cambios. Mínimo enfisema pulmonar, sin cambios. Ateromatosis cálcica aortocoronaria y de troncos supraaórticos. Disminución de calibre de la vena cava inferior distal.